Hallazgos: Árbol tráqueo-bronquial principal permeable. Evaluación de parénquima pulmonar limitada, por presencia de artefacto de movimiento respiratorio. Nódulo de 8 mm en segmento ápico posterior del lóbulo superior izquierdo. Nódulo de 3 mm, subpleural en segmento lingular inferior, nódulo subpleural de 4 mm en segmento basal posterior del lóbulo inferior izquierdo. En el mediastino no observo adenopatías. La aorta torácica se ve elongada, tortuosa y con calcificaciones parietales, también presentes en las arterias coronarias. Corazón aumentado de tamaño, con aumento de calibre de la aurícula izquierda. La arteria pulmonar principal se ve permeable, defecto de llene que compromete la rama interlobar izquierda, compatible con un tromboembolismo pulmonar, el cual se extiende hacia sus ramas segmentarias. No observo derrame pleural ni pericárdico, tampoco hay calcificaciones pericárdicas.
Impresión: Tromboembolismo pulmonar. Derrame lobar inferior a izquierda. Nódulos pulmonares de naturaleza indeterminada. Ateromatosis aorto-coronaria.